Tomografía computada de tórax

Hallazgos:
Vía aérea principal permeable. Leve engrosamiento bronquial. No se observan focos de condensación. Pequeñas opacidades en vidrio esmerilado peribroncovasculares en los lóbulos superior derecho e inferiores. Dos nódulos sólidos de 4 mm en el segmento basal lateral del lóbulo inferior derecho (imágenes 185 y 198) y otro de 3 mm en el segmento basal posterior del lóbulo inferior izquierdo (imagen 198). No se identifica derrame pleural ni pericárdico. Corazón de tamaño normal. Extensa ateromatosis coronaria. Grandes vasos mediastínicos de calibre normal. Ateromatosis aórtica y de vasos supraaórticos. No se observan linfonodos mayores de 10 mm. No se identifican lesiones óseas de aspecto agresivo. Tiroides levemente aumentada de tamaño. Clips en el lecho vesicular. Cambios post gastrectomía en manga, con pequeña hernia hiatal de 25 mm.

Impresión:
Pequeñas opacidades pulmonares en vidrio esmerilado bilaterales, inespecíficas, con mayor probabilidad residuales. Ateromatosis aortocoronaria y de vasos supraaórticos. Bocio leve.